Antecedentes clínicos de hipertensión pulmonar en estudio. Hallazgos. Tráquea y bronquios de calibre normal, permeables. No se identifican lesiones nodulares pulmonares ni áreas de condensación. No hay evidencias de engrosamiento septal ni nódulos. Superficies pleurales normales. Corazón de tamaño y configuración normales, sin dilatación de cavidades derechas. Pericardio no engrosado. Arteria pulmonar de 20 mm. No se identifican defectos tromboembólicos ni retracción vascular. No se observa evidente dilatación de arterias bronquiales. Aorta de calibre y trayecto normales. Vena cava superior y troncos vasculares de calibre normales. No se identifican adenopatías en mediastino. Esófago sin lesiones. Pared torácica sin lesiones. No se identifican lesiones óseas. Esteatosis hepática difusa como hallazgo incidental.

IMPRESIÓN:
Examen sin hallazgos significativos.